TOMOGRAFÍA COMPUTADA DE TÓRAX
HALLAZGOS: Vía aérea principal permeable. No se observa focos de condensación ni nódulos pulmonares mayores de 4 mm. No se observa derrame pleural. Grandes vasos mediastínicos de trayecto y calibre normal. Corazón de tamaño normal. Linfonodos mediastínicos de tamaño normal. Pequeñas hernias diafragmáticas posteriores con contenido adiposo. Esqueleto torácico sin lesiones destructivas.
IMPRESIÓN DIAGNÓSTICA: Examen sin evidencias de diseminación secundaria.